Tomografía computada de tórax
Hallazgos: Examen técnicamente adecuado, con buena opacificación de arteria pulmonar y sus ramas. Se observa un defecto de llene central en la rama para el lóbulo superior izquierdo, y rama lobar inferior ipsilateral compatible con un trombo. Tronco arteria pulmonar dilatado, mide 35 mm. Corazón de tamaño aumentado, a expensas de las cavidades derechas. Sutura metálica en la aorta ascendente. Placas ateromatosas calcificadas en el arco aórtico. Derrame pleural derecho leve. No se observa linfonodos mediastínicos aumentados de tamaño. Árbol traqueo-bronquial principal permeable. Múltiples opacidades en vidrio esmerilado, parcheadas, de distribución global, asociadas a engrosamiento septal liso de predominio en las bases. Puede corresponder a congestión pulmonar, menos probable a un compromiso inflamatorio-infeccioso. Esqueleto torácico sin lesiones infiltrativas evidentes. Suturas metálicas de esternotomía, continúas. Cateter de dialisis que ingresa por region cervical izquierda con tercio distal en vena cava superior..
Impresión diagnóstica: Hallazgos compatibles con tromboembolismo pulmonar, con signos de hipertension pulmonar, sin signos de sobrecarga derecha. Crecimiento de auricula izquierda. Focos de esmerilado y engrosamiento septal liso bilateral, pueden corresponder a congestión pulmonar, menos probable a un compromiso inflamatorio infeccioso. Derrame pleural derecho leve. Ateromatosis aórtica